TC de tórax
Hallazgos: Vía aérea central permeable. No se observa focos de condensación ni nódulos sospechosos. Banda atelectásica lingular inferior. Dos calcificaciones puntiformes pleurales posteriores a izquierda, inespecíficas. No se observa derrame pleural ni pericárdico. Corazón de tamaño normal. Calcificaciones coronarias. Grandes vasos mediastínicos elongados y de calibre normal. Origen común de ACC izquierda y tronco braquiocefálico como variante. Ateromatosis cálcica parietal aórtica y supraaórtica. Adenopatías epipericárdicas derechas de 11 y 6 mm, de similar tamaño respecto a TC de noviembre de 2019. Linfonodo prominente retrocural derecho de 6 mm, de similar tamaño. No se observa otras adenopatías mediastínicas. Tiroides de tamaño conservado, nódulos hipodensos a izquierda de hasta 10 mm. No se observa lesiones óseas de aspecto agresivo. Cambios degenerativos multisegmentarios de la columna cérvico-dorsal, con aumento de la cifosis dorsal.
Impresión: Adenopatías epipericárdicas derechas, sin cambios desde noviembre de 2019. Ateromatosis aortocoronaria y supraaórtica. Nódulos tiroideos izquierdos.